Descripción de hallazgos:
Tráquea y árbol bronquial principal izquierdo permeable. Leve disminución de calibre de las ramas segmentarias del lóbulo superior derecho y disminución del calibre del bronquio intermedio secundario a compresión extrínseca. Gran masa cavitada que ocupa segmento posterior del lóbulo superior derecho y superior del inferior que mide 9,5 x 9,7 cm, la cual impresiona tener niveles hidroaéreos. Áreas de atenuación en vidrio esmerilado y condensación que rodean la masa pulmonar y se extienden al lóbulo medio e inferior. Múltiples nódulos pulmonares sólidos bilaterales, el de mayor tamaño ubicado en el segmento lateral del lóbulo medio de 13 mm (imagen 226) Engrosamiento liso intersticial interlobulillar principalmente del lóbulo inferior derecho, que puede estar en contexto de linfangitis carcinomatosa o un bloqueo linfático. Leve enfisema paraseptal y centroacinar apical bilateral. Atelectasia subsegmentaria basal derecha. No observo derrame pleural. Corazón de tamaño normal. Mínimo derrame pericárdico. Grandes vasos mediastínicos de calibre y trayecto normales. Mínimas placas calcificadas aóticas. Extensas adenopatías mediastínicas e hiliares bilaterales, de mayor tamaño a derecha, confluentes y que es de confunden con la extensión biliar de la masa previamente descrito Adenopatías cervicales bajas bilaterales, mayores a derecho, de hasta 24 mm de diámetro. Adenopatía axilar derecha de 13 mm en su eje menor. Nódulo subcutáneo dorsal derecho de 9 mm. Lesión lítica del cuerpo vertebral y elementos posteriores derechos del cuerpo vertebral de T11, asociado a componente de partes blandas.

Impresión:
Gran masa pulmonar derecha cavitada, compatible con neoplasia pulmonar sobreinfectada. Extenso compromiso secundario caracterizado por nódulos pulmonares bilaterales, adenopatías mediastínicas, cervicales bajas y axilares y lesión lítica de T11. Engrosamiento intersticial interlobulillar liso, que puede corresponder a linfangitis carcinomatosa o bloqueo linfático. Mínimo derrame pericárdico. Ateromatosis aótica.